TC de tórax

Descripción de hallazgos:
Se logra adecuado contraste a nivel de arteria pulmonar y ramas segmentarias. No se observan defectos de llene sugerentes de trombos. Arteria pulmonar a nivel de la bifurcación de calibre normal. Corazón de tamaño normal. Árbol tráqueo-bronquial principal permeable. Tubo traqueal a 13 mm sobre la carina. Grandes vasos mediastínicos de trayecto y calibre normales. Catéteres (2) venosos centrales yugular y subclavio izquierdos con extremos en vena cava superior. Extensas condensaciones pulmonares bilaterales difusas. Leve derrame pleural izquierdo. No se observa linfonodos mediastínicos aumentados de tamaño. Sonda transesofágica avanazada al estómago.

Impresión:
Examen negativo para tromboembolismo pulmonar. Extensas condensaciones pulmonares bilaterales difusas. Leve derrame pleural izquierdo.